Hallazgos: Traquea y bronquios permeables, de calibre conservado. Artefactos de movimiento que limita la interpretación. Focos de relleno alveolar de distribución peribronquial y periférica en lóbulos inferiores y bandas atelectásicas. No se observa derrame pleural. Grandes vasos mediastínicos trayecto y calibre conservado. Aterosclerosis aórtica y coronaria. No se observan linfonodos hiliares o mediastínicos aumentado de tamaño. Corazón de tamaño normal. Sonda enteral avanzada al abdomen.
Impresión: Opacidad de relleno alveolar basal bilateral que puede corresponder un compromiso infeccioso.